TC DE TÓRAX

DESCRIPCIÓN DE HALLAZGOS:
Árbol tráqueo-bronquial principal permeable. No se observa foco de condensación. Atelectasia subsegmentaria en la língula. Nódulo sólido en el segmento medial del lóbulo medio de 4 mm (imagen 20) y otro en el segmento basal posterior del lóbulo inferior izquierdo de 5 mm (imagen 106). Corazón de tamaño normal. No observo derrame pericárdico. Grandes vasos mediastínicos de calibre y trayecto conservados. No se observa engrosamiento ni derrame pleural. No se observa linfonodos hiliares ni mediastínicos aumentados de tamaño. Linfonodo calcificado paratraqueal derecho. Algunas calcificaciones nodulares pleurales mediastínicas inferiores. Esqueleto torácico sin lesiones traumáticas ni destructivas. Cambios degenerativos de la columna lumbar.

IMPRESIÓN DIAGNÓSTICA:
Pequeños nódulos pulmonares, de aspecto indeterminado.